Informe de TC de tórax

Hallazgos:
Examen técnicamente adecuado, con buena opacificación de la arteria pulmonar y sus ramas. No se observan defectos de llene en el árbol arterial pulmonar compatibles con trombos. Tronco de la arteria pulmonar de 30 mm de diámetro. Cámaras cardiacas de tamaño conservado, con relación VD/VI < 1. Grandes vasos mediastínicos elongados. Placas de ateroma calcificadas marginales en tercio proximal de la arteria subclavia derecha, tronco braquiocefálico y carótida común izquierda En el cayado aórtico se observan importantes placas de ateroma de componente mixto en su aspecto supero lateral izquierdo, otras pequeñas placas calcificadas a nivel de la aorta descendente. No se observan linfonodos mediastínicos aumentados de tamaño. No se observa derrame pleural ni pericárdico. Árbol traqueo-bronquial principal permeable. Pulmones adecuadamente insuflados, sin imágenes de condensación ni nódulos mayores de 6 mm. En el segmento basal posterior izquierdo se observa nódulo subpleural de morfología triangular con aspecto de linfonodo intrapulmonar. Bandas atelectásicas subsegmentarias en lóbulo medio y língula. El cuerpo vertebral de T7 presenta morfología en cuña. El cuerpo vertebral de L2 presenta leve con cavidad de su plataforma superior.

Impresión:
Examen negativo para TEP. Dilatación de la arteria pulmonar. Ateromatosis cálcica de aorta descendente y vasos mediastínicos superiores. Ateromatosis componente mixto en el cayado aórtico Acuñamiento del cuerpo vertebral de T7, de aspecto secuelar. Concavidad de la plataforma vertebral de L2 que podría corresponder a fractura flexocompresiva.